Descripción de hallazgos:
Tráquea y bronquios principales permeables, de calibre normal. Focos de condensación en los segmentos superiores, basales anterior, posterior y laterales de ambos lóbulos inferiores. Se asocia a áreas en vidrio esmerilado en ambos lóbulos superiores y medio. No se identifica derrame pleural ni neumotórax. No se observa linfonodos mediastínicos mayores de 10 mm. Corazón de tamaño normal. Sin derrame pericárdico. Aorta ascendente dilatada, mide hasta 41 mm. Arco aórtico y aorta descendente de calibre normal. Tronco de la arteria pulmonar de 27 mm. Extensas placas calcificadas en aorta, vasos supraaórticos y coronarias. Esqueleto torácico sin lesiones infiltrativas ni traumáticas evidentes. Osteopenia difusa. En la mama izquierda se identifica un nódulo con densidad partes blandas y calcificaciones periféricas de 14 mm. Incidentalmente se identifica disminución difusa de la densidad del parénquima hepático, sugerente de esteatosis.

Impresión:
Hallazgos descritos son sugerentes de neumonía multifocal por covid-19. Dilatación aneurismática de la aorta ascendente. Nódulo en mama izquierda. Ateromatosis aortocoronaria. Esteatosis hepática.